Hallazgos:
Árbol traqueobronquial principal permeable. No se observan focos de condensación ni nódulos pulmonares mayores a 5 mm. Sin derrame pleural ni engrosamientos pleurales. Grandes vasos mediastínicos de trayecto y calibre normales. Corazón de tamaño normal, sin derrame pericárdico. No se observan linfonodos en el mediastino aumentados de tamaño. Sin lesiones óseas de aspecto agresivo.

Impresión diagnóstica:
Examen sin evidencia de hallazgos patológicos.